TC de tórax

Hallazgos:
Artefacto de movimiento respiratorio e hipoinsuflación. Se logra adecuada opacificación de la arteria pulmonar y de sus ramas principales. Se observan defectos de llene que comprometen las ramas arteriales para los segmentos superior, basal posterior y basal lateral del lóbulo inferior izquierdo, y segmentos apical y anterior del lóbulo superior derecho. También se observan otros dudosos defectos de llene para los segmentos basales posterior y lateral del lóbulo inferior derecho. Tronco de la arteria pulmonar de calibre normal, mide 24 mm. Dilatación de cavidades derechas, con relación VD / VI mayor de 1. Tenues calcificaciones coronarias. Pericardio fino, sin derrame. Derrame pleural laminar derecho. Aorta torácica de calibre normal, con ateromatosis mixta. Troncos vasculares supraaórticos elongados, con placas ateromatosas mixtas. Vía aérea central principal permeable. No se observa focos de condensación. Atenuación en vidrio esmerilado difusa bilateral y engrosamiento liso difuso de los septos de aspecto congestivo. Banda parenquimatosa basal derecha y subsegmentarias izquierdas. Esqueleto torácico sin lesiones agresivas evidentes. Divertículos de colon.

Impresión diagnóstica:
Signos de tromboembolismo pulmonar bilateral segmentario reciente, asociado a dilatación de cavidades derechas, lo que puede traducir sobrecarga. Signos de congestión pulmonar. Derrame pleural laminar derecho. Ateromatosis aortocoronaria y de vasos supraaórticos.